Informe de TC de tórax
Hallazgos: Vía aérea principal permeable, con algunas secreciones en el lumen de la tráquea. Han aumentado significativamente de tamaño de los múltiples nódulos y masas pulmonares y pleurales bilaterales, especialmente a derecha, determinando disminución de volumen de dicho pulmón. Las masas de mayor tamaño se ubican peribroncovasculares en los lóbulos inferiores, a izquierda invaden los bronquios segmentarios. Leve engrosamiento septal nodular en el pulmón derecho. Leve derrame pleural bilateral. A derecha, la pleura presenta extenso engrosamiento nodular y algunas imágenes hiperdensas en la región posterior. Grandes vasos mediastínicos de calibre conservado. Calcificaciones parietales aórticas. Corazón de tamaño normal. Leve cantidad de líquido pericárdico. Calcificaciones coronarias. No se observa adenopatías mediastínicas, según criterio de tamaño. Ha aparecido imágenes osteolíticas con componente de partes blandas en los arcos costales anteriores derechos 5º y 6º.
Impresión diagnóstica: Extenso compromiso neoplásico pulmonar y pleural de predominio a derecha, significativamente mayor que en examen previo. Lesiones osteolíticas costales anteriores derechas compatibles con implantes secundarios. Signos de linfangitis carcinomatosa a derecha. Ateromatosis aortocoronaria.